Hallazgos: Examen técnicamente adecuado, con buena opacificación de la arteria pulmonar y sus ramas. No se observan defectos de llene en el árbol arterial pulmonar compatibles con trombos. Tronco de la arteria pulmonar de 21 mm de diámetro. Cámaras cardiacas de tamaño conservado, con relación VD/VI < 1. Grandes vasos mediastínicos sin alteraciones. No se observan linfonodos mediastínicos aumentados de tamaño. Superficies pleurales y pericardio sin alteraciones. Árbol traqueo-bronquial principal permeable. No se observan imágenes de condensación ni nódulos mayores de 4 mm. Quiste aislado de 10 mm en LSD. Finas bandas atelectásics bibasales. Esqueleto torácico sin lesiones traumáticas ni infiltrativas evidentes. Pequeña hernia de 18 mm con contenido adiposo en relación al pilar diafragmático derecho.
Impresión diagnóstica: Examen sin evidencias de tromboembolismo pulmonar. Quiste pulmonar aislado en LSD.